Informe de TC de tórax

Hallazgos:
No se observan defectos de llenado sugerentes de trombos. Árbol tráqueo-bronquial principal permeable. Grandes vasos mediastínicos de trayecto y calibre normal. Tronco de arteria pulmonar tiene un calibre de 26 mm. Pulmones bien insuflados, sin imágenes de condensación ni nódulos. No se observa derrame pleural. No se observa linfonodos mediastínicos aumentados de tamaño. Corazón de tamaño normal.

Impresión:
Examen sin evidencias de tromboembolismo pulmonar.